Hallazgos: Árbol traqueo-bronquial principal permeable. Pulmones adecuadamente insuflados, sin imágenes de condensación ni nódulos. Superficies pleurales y pericardio sin alteraciones. Corazón de tamaño normal. Ateromatosis coronaria. Grandes vasos mediastínicos de trayecto y calibre normales. Ateromatosis aórtica y vasos supraaórticos. Adenopatía subcarinal de 11 mm. Engrosamiento parietal de aspecto inflamatorio de los dos tercios proximales del esófago, identificando en su tercio distal un cuerpo extraño de densidad ósea de 27 mm de diámetro transverso y 25 mm de diámetro cefalocaudal, inmediatamente proximal a este se identifica una aparente pérdida de continuidad de la mucosa esofágica posterior, que impresiona de origen artefactual, sin neumomediastino ni cambios inflamatorios circundantes. Esqueleto torácico sin lesiones de aspecto agresivo.
Impresión: Cuerpo extraño esofágico, asociado a esofagitis proximal. Sin signos de perforación esofágica. Adenopatía mediastínica, inespecífica. Ateromatosis aorto-coronaria y de vasos supraaórticos.